TC de tórax
Descripción de hallazgos: Árbol traqueo-bronquial principal permeable, con tubo endotraqueal a 40mm de la carina. Persiste moderado neumotórax derecho, aunque impresiona ser de leve menor cuantía que en estudio previo. Tubos de drenaje pleural basal derecho, apoyado sobre la superficie diafragmática y apical ipsilateral ingresando por tercer espacio intercostal. Condensación y atelectasia de LID Condensación asociada a cavitaciones y neumatoceles de LSD, algunos de ellos periféricos y los cuales se relacionan con el árbol bronquial. Impresiona existir una mínima reexpansión del lóbulo medio y remanente del segmento anterior del LSD Leve derrame pleural izquierdo. Grandes vasos mediastínicos de trayecto y calibre conservados. El tronco de la arteria pulmonar mide 27mm. Placas ateromatosas calcificadas aorto-coronarias. Corazón de tamaño normal. Mínima cantidad de líquido pericárdico. Linfonodos mediastínicos de leve menor tamaño. Menor extensión enfisema en las partes blandas de la pared torácica.
Impresión: Leve menor cuantía de neumotórax derecho, asociado a discreta reexpansión del LM y remanente de segmento anterior del LSD. Extensa condensación cavitada en el LSD con formación de neumatoceles. No es posible descartar una fístula broncopleural. Atelectasia y condensación en el lóbulo inferior derecho. Menor extensión de enfisema en las partes blandas de la pared torácica.